Tomografía computada de tórax

Hallazgos:
Se logra una adecuada opacificación de arteria pulmonar y sus ramas. Tronco de la arteria pulmonar de calibre normal (2,6 cm), hay defectos de llene compatibles con trombo en las ramas segmentarias medial del lobulo medio y basal posterior del LID. Corazón de tamaño normal, relación ventrículo derecho- ventrículo izquierdo igual a 1. No observo derrame pericárdico. Árbol traqueo bronquial principal permeable. Se observan algunas opacidades en vidrio esmerilado en el lóbulo medio y superior derecho. Derrame pleural bilateral de moderada cuantía, asociado a atelectasia pasiva de segmentos basales posteriores de ambos pulmones. Ateromas mixtos parietales de arco aórtico y aorta descendente. No observo linfonodos mediastínicos mayores a 10 mm. Aumento de tamaño de la tiroides, estudiar dirigidamente con ultrasonido.

Impresión diagnóstica:
Tromboembolismo pulmonar. Derrame pleural bilateral de moderada cuantía. Bocio.